Hallazgos:
Vía aérea traqueo-bronquial permeable. Pulmones sin imágenes de condensación, ni imágenes nodulares. En segmento lingular se observa atelectasia subsegmentaria. Superficies pleurales y pericárdicas sin alteraciones. Corazón de tamaño normal. Grandes vasos mediastínicos de trayecto y calibre normales. El tronco de la arteria pulmonar mide 24 mm y la aorta ascendente mide 33 mm. No se observan linfonodos mediastínicos. Esqueleto óseo sin alteraciones destructivas. Cambios degenerativos en segmentos torácicos de columna vertebral. Aumento de tamaño del lóbulo tiroideo derecho que se proyecta al mediastino por el lado del esófago. Cambios quirúrgicos de páncreas.

Impresión:
Atelectasia subsegmentaria lingular. Aumento de tamaño del lóbulo tiroideo derecho.